Descripción de hallazgos:
Árbol traqueo bronquial principal permeable. Múltiples lesiones nodulares de contornos espiculados en ambos campos pulmonares, sin cambios significativos con respecto a examen previo. No se observan nuevas lesiones. No se observa derrame pleural, ni neumotórax. Grandes vasos mediastínicos de calibre y trayecto conservado. Placa de ateroma calcificada en aorta descendente y en origen de arteria subclavia izquierda. Corazón de tamaño normal. Linfonodo paratraqueal derecho de 5 mm. Hernia hiatal esofágica. Lesiones nodulares tiroidea, sin cambios con respecto a examen previo. Reservorio y catéter de quimioterapia subclavio derecho con extremo distal insinuado en aurícula derecha. Masa cervical inferior izquierda ya descrita en exámenes previos, sin cambios significativos. Persiste lesión esclerótica de cuerpo vertebral de C7 de similares características en relación a examen previo.

Impresión:
Múltiples nódulos pulmonares y masa cervical izquierda, sin cambios significativos. Ateromatosis cálcica aorta y de tronco supraaórtico. Hernia hiatal esofágica.